Hallazgos: Arbol traqueo-bronquial principal permeable. Persiste una alteración severa de la fractura pulmonar caracterizada principalmente por panal de distribución preferente basal periférica asociado extenso vidrio esmerilado de predominio perihiliar. Respecto al estudio previo se ve aumento del componente vidrio esmerilado, y leve mayor extensión del panal. No se observa derrame pleural. Corazón de tamaño conservado. Leve derrame pericárdico. Grandes vasos mediastínicos de trayecto habitual. El tronco de la arteria pulmonar mide 32 mm, la aorta ascendente mide 34 mm. Ateromatosis calcificada aórtica, del arco y porción descendente. Linfonodos mediastínicos menores a 10 mm. Esqueleto torácico sin lesiones. Cambios postquirúrgicos de by pass gástrico.
Impresión diagnóstica: Enfermedad pulmonar difusa con fibrosis avanzada, con aumento del vidrio esmerilado y la panalización. Arteria pulmonar levemente dilatada. Leve derrame pericárdico. Ateromatosis calcificada aórtica